Informe de TC de tórax
Hallazgos: Árbol traqueo-bronquial principal permeable. No se observa imágenes de condensación. Nódulos sólidos de 5 y 6 mm en el segmento basal lateral del lóbulo inferior derecho (Imagen 199 y 205 respectivamente). Tres nódulos sólidos en el segmento basal lateral del lóbulo inferior izquierdo, el mayor de ellos subpleural de 5 mm. (Imagen 226) Atelectasias subsegmentarias en ambos segmentos basales posteriores de lóbulos inferiores. Mínima cantidad líquido pleural en la base izquierda. Corazón de tamaño normal. Placas calcificadas de vasos coronarios. No se observa derrame pericárdico. Grandes vasos mediastínicos de calibre y trayecto conservados. Ateromatosis calcificada aórtica. No se observa linfonodos mediastínicos aumentados de tamaño. Mínima deformidad cortical costal izquierda que debe corresponder a las fracturas visibles en ecotomografía. Focos de dosis en el cuerpo vertebral de T8. Pequeña hernia diafragmática posterior derecha, con contenido adiposo, sin signos de complicación.
Impresión: Mínimo derrame pleural izquierdo. Nódulos pulmonares bilaterales, inespecíficos. Ateromatosis aórtica.